Informe de TC de tórax
Hallazgos: Árbol traqueo-bronquial principal permeable. Múltiples calcificaciones pulmonares, algunas con morfología en roseta, predominantemente periféricas y en ápices pulmonares y en menor medida a lóbulo medio e inferior derecho. Bandas atelectásicas en ambos lóbulos inferiores. No se identifica nódulos pulmonares sospechosos. No se observa derrame pleural ni pericárdico. Dudoso defecto de llene en rama arterial pulmonar para el segmento apical del lóbulo superior derecho. Relación VD/VI menor a 1. Persiste estenosis de la unión cavo-atrial descrita estudio previo, con reflujo hacia la vena ácigos. Tronco de la arteria pulmonar mide 26 mm de diámetro. Grandes vasos mediastínicos sin alteraciones. Ateromatosis calcificada aortocoronaria y de vasos supraaórticos. Linfonodo de 6 mm en la cadena mamaria derecha. No se observa linfonodos mediastínicos mayores de 10 mm. placa pleural calcificada a la superficie diafragmática ambos lados. Esclerosis difusa de los cuerpos vertebrales, que pudiese estar en contexto de enfermedad renal. No se identifican lesiones traumáticas , o destructivas del esqueleto torácico.
Impresión: Estenosis de la unión entre la vena cava superior y aurícula derecha, con reflujo venoso a través del sistema ácigos. Calcificaciones pulmonares, sin cambios significativos. Bandas atelectásicas en ambos lóbulos inferiores. Ateromatosis aortocoronaria y de vasos supraaórticos. Esclerosis de los cuerpos vertebrales, posiblemente por osteodistrofia renal Dudoso defecto en rama subsegmentaria de arteria pulmonar, según valoración clínica a considerar eventual angiotomografía.